TC de tórax

Hallazgos:
Persiste leve neumotórax derecho. Ha disminuido significativamente el derrame pleural hemático derecho, actualmente leve. No se observa signos de sangrado activo. Atelectasia parcial de los lóbulos inferiores y en banda en lóbulo medio y língula. Tubo de drenaje pleural derecho con extremo en la región apical y medial del espacio pleural. Derrame pleural laminar izquierdo. Persiste enfisema de partes blandas torácico derecho. Significativo aumento de volumen de los músculos de la región dorsal derecha, con leve mayor densidad que los músculos contralaterales y algunas imágenes hipodensas pequeñas en su espesor y bajo la fascia, de aspecto líquido, con un espesor máximo de aproximadamente 13 mm. Resto del estudio sin variaciones significativas.

Impresión diagnóstica:
Significativa disminución del hemoneumotórax derecho. Hematoma muscular dorsal derecho en evolución, de mayor tamaño que en examen previo. No se observa signos de sangrado activo. Derrame pleural laminar izquierdo. Atelectasias bilaterales.